ANTECEDENTES:
Enfisema pulmonar. Tabaquismo activo. Disnea. Enfermedad renal crónica. Se compara con tomografía del año 2014

HALLAZGOS:
Tráquea y bronquios permeables. Engrosamiento de paredes bronquiales de contorno liso y bien definido, mayor que en el estudio anterior. Enfisema pulmonar centrolobulillar y paraseptal moderado, similar al estudio previo. No se observan focos de condensación o nódulos mayores de 4 mm. Superficies pleurales normales. Aorta torácica y arteria pulmonar de calibre conservado. Placas de calcio en la pared aórtica y arterias coronarias. Corazón de tamaño normal. Linfonodos hiliares y mediastínicos normales. Estructura ósea sin lesiones destructivas o infiltrativas.

IMPRESIÓN:
Enfisema pulmonar moderado. Signos inflamatorios bronquiales. Aterosclerosis aórtica y coronaria.